Hallazgos:
El examen muestra una disección aórtica tipo Standford B con flap de disección ubicado inmediatamente caudal al origen de la subclavia izquierda y que se extiende hasta la porción más proximal de la arteria ilíaca común izquierda. Presenta un punto de entrada/reentrada a la altura del cuerpo vertebral D9. El lumen falso se encuentra parcialmente trombosado en el arco aórtico y la aorta descendente proximal torácica. Todas las ramas aórticas principales son dependientes del lumen verdadero con excepción de la arteria renal izquierda la cual presenta una disección parcial de su lumen disminuyendo el calibre del lumen verdadero, sin embargo el riñón izquierdo se contrasta adecuadamente en fase portal, sin evidenciar zonas hipocaptantes sugerentes de infartos renales. El diámetro máximo de la aorta es de 36 mm, a nivel de la aorta ascendente. No se observan defectos de llene en el árbol arterial pulmonar compatibles con trombos. Tronco de la arteria pulmonar de 27 mm de diámetro. Cámaras cardiacas de tamaño conservado, con relación VD/VI < 1. Pericardio sin alteraciones. Grandes vasos mediastínicos sin alteraciones. No se observan linfonodos mediastínicos aumentados de tamaño. Leve derrame pleural izquierdo, Árbol traqueo-bronquial principal permeable. Pulmones, sin imágenes de condensación. No se identifican nódulos sospechosos. Atelectasias subsegmentarias bibasales. Hígado de forma y tamaño normales. Se observa disminución difusa de su densidad. Se identifican cinco lesiones quísticas de aspecto simple de hasta 20 mm ubicadas en el segmento II, IVa y VII. Vena porta, hepáticas y vena cava inferior permeables. Vesícula distendida con material hiperdenso en su interior compatible con extensión vicariante. Vía biliar fina. Páncreas, bazo, suprarrenales de tamaño y forma normales. Riñones bien posicionados de forma, tamaño y grosor parenquimatoso normales. Se identifican tres quistes de aspecto simple de hasta 15 cm, dos ubicados a derecha y uno a izquierda. No se observa hidronefrosis, nefrolitiasis ni colecciones perirrenales. Uréteres finos, con restos de contraste en su interior. Vejiga poco distendida con medio de contraste y balón de sonda Foley en su interior. No se observa líquido peritoneal. No se identifican lesiones óseas traumáticas ni destructivas.

Impresión:
Disección aórtica de aspecto subagudo crónico de tipo Standford B según lo descrito.